Informe de TC de tórax

Hallazgos:
Examen técnicamente limitado por artefacto de movimiento respiratorio. Árbol traqueo-bronquial principal permeable, de paredes engrosadas. Opacidades reticulares en áreas de declive, en contexto de fenómenos hipoventilatorios bibasales. No se observa imágenes de condensación ni nódulos sospechosos. Superficies pleurales y pericardio sin alteraciones. Corazón de tamaño normal. Aorta y arteria pulmonar de calibre normal. No se observa adenopatías mediastinicas ni hiliares. Secuelas de fracturas en arcos costales inferiores bilaterales.

Impresión:
Examen sin hallazgos patológicos significativos.